Tomografía computada de tórax

Hallazgos:
Tráquea y bronquios principales permeables. Pequeños traqueoceles en el aspecto posterolateral derecho de la tráquea. Pulmones sin condensaciones ni nódulos sospechosos. Pequeños nódulos bilaterales completamente calcificados, benignos. Pericardio sin alteraciones. No se observa derrame pleural. Grandes vasos mediastínicos de calibre y trayecto normal. Algunas placas ateromatosas cálcicas en porción sinusal y descendente de la aorta. También se definen placas calcificadas en origen de ambas arterias subclavias. Corazón de tamaño normal. Calcificaciones en vasos coronarios derechos e izquierdos. No se observa linfonodos mediastínicos mayores de 10 mm. Adenopatía cervical baja izquierda de 12 mm. Esqueleto torácico sin lesiones destructivas ni infiltrativas evidentes.

Impresión diagnóstica:
Ateromatosis aortocoronaria y de vasos supraaórticos. Adenopatía cervical baja izquierda.